Hallazgos: Vía aérea principal permeable. No se observan focos de condensación. Atelectasia de los lóbulos inferiores, subtotal a izquierda y subsegmentaria a derecha. Leve derrame pleural bilateral, mayor a izquierda. Leve neumotórax izquierdo, posiblemente post-procedimiento. Corazón de tamaño normal. Derrame pericárdico de leve cuantía. Tubo de drenaje pericárdico ingresando por el aspecto anterolateral del 5° espacio intercostal izquierdo, con extremo distal adyacente a la aurícula derecha, en relación a bolsillo con líquido. Grandes vasos mediastínicos de calibre normal, permeables. Masa sólido-quística heterogénea en el mediastino anterior y superior, parasagital derecha; que contacta la pleura mediastínica y las estructuras broncovasculares vecinas hacia lateral. Hacia posterior contacta el pericardio. Hacia anterior se extiende a los planos celular subcutáneo, muscular (pectoral mayor) y óseo, determinando reacción perióstica esternal difusa de aspecto agresivo y resorción cortical en el aspecto posterior del cuerpo. Adenopatías axilar izquierda y paracardíacas bilaterales.
Impresión diagnóstica: Masa sólido-quística del mediastino anterior y superior, con extensión a la pared torácica adyacente, considerar oetiología neoplásica como primera posibilidad. Neumotórax izquierdo de leve cuantía, posiblemente post-procedimiento. Atelectasia subtotal del lóbulo inferior izquierdo y sugsegmentaria del inferior contralateral. Leve derrame pericárdico, con tubo de drenaje. Adenopatías axilar izquierda y paracardíacas bilaterales.